Hallazgos:
Tráquea y bronquios principales permeables. Banda mucosa en bronquio fuente derecho. No se observan focos de condensación ni nódulos sospechosos. Pequeños nódulos menores de 3 mm en el segmento apical del lóbulo superior derecho (imagen 60), lingular superior (imagen 142), basal posterior (imagen 227) y superior del lóbulo inferior derecho (imagen 138), sin cambios. Banda pleuroparenquimatosa atelectásica basal derecha. No se identifica derrame pleural ni pericárdico. Corazón de tamaño normal. Grandes vasos mediastínicos de calibre conservado. Ateromatosis aórtica. No se observan linfonodos aumentados de tamaño. Linfonodos mediastínicos calcificados. Lesión focal hipodensa de 25 mm en el segmento VI hepático, impresiona mantener similar tamaño respecto estudio previo. Calcificación puntiforme de la glándula suprarrenal derecha, de aspecto residual. Esqueleto torácico sin lesiones de aspecto agresivo.

Impresión diagnóstica:
Pequeños nódulos pulmonares bilaterales, indeterminados. Ateromatosis aórtica. Lesión focal hepática parcialmente caracterizable en este estudio no contrastado.